Informe de TC de tórax
Hallazgos: Aorta torácica de calibre y trayecto conservados en todos sus segmentos. No se observa flap de disección, hematoma intramural ni cambios inflamatorios perivasculares. Orígenes de los troncos supraaórticos, tronco celíaco, arteria mesentérica superior y arterias renales permeables y de calibre normal. Válvula aórtica tricúspide, sin nódulos ni engrosamiento de sus velos. No se observa colecciones perivalvulares. Tronco de la arteria pulmonar de 29 mm de diámetro. Corazón de tamaño normal. Ateromatosis cálcica coronaria. El origen de las arterias coronarias es normal. Linfonodos mediastínicos de tamaño normal. Linfonodos hiliares derechos levemente aumentado de tamaño hasta 10 mm. Superficies pleurales y pericardio sin alteraciones. No se observa derrame. Árbol traqueo-bronquial principal permeable. Han aparecido condensaciones peribroncovasculares y periféricas de morfología alargada en los lóbulos inferiores, algunos con distribución perilobulillar. En el lóbulo medio ha aparecido un nódulo peribroncovascular que contacta la superficie pleural inferior, cavitado, que mide aproximadamente 15 mm. Esqueleto torácico sin lesiones.
Impresión diagnóstica: Focos de condensación de lóbulos inferiores, que pueden corresponder a neumonía organizada. Nódulo cavitado periférico en el lóbulo medio, sugerente de émbolo séptico. Pequeñas adenopatías hiliares derechas. Ateromatosis cálcica coronaria.